Tomografía computada de tórax

Hallazgos:
Examen técnicamente adecuado, con buena opacificación de la arteria pulmonar y sus ramas. No se observan defectos de llene en el árbol arterial pulmonar compatibles con trombos. Tronco de la arteria pulmonar de 25 mm de diámetro. Cardiomegalia leve. Cámaras cardiacas con relación VD/VI < 1. Grandes vasos mediastínicos sin alteraciones. No se observan linfonodos mediastínicos aumentados de tamaño. Superficies pleurales y pericardio sin alteraciones. Árbol traqueo-bronquial principal permeable. Pequeño laringocele derecho con contenido aéreo. Pulmones sin imágenes de condensación ni nódulos mayores de 4 mm. Finas atelectasias subsegmentarias bilaterales. Engrosamiento intersticial subpleural de las porciones dependientes de ambos lóbulos pulmonares inferiores, que impresiona traducir hipoinsuflación pulmonar, pareciendo menos probable una fibrosis inicial. Pequeño quiste aéreo apical derecho y mínimo enfisema centroacinar. Esqueleto torácico sin lesiones traumáticas ni infiltrativas evidentes. Esplenomegalia no caracterizable en estas imágenes.

Impresión:
Examen sin evidencias de tromboembolismo pulmonar. Mínimo enfisema centroacinar. Esplenomegalia.